Descripción de hallazgos:
Árbol tráqueo bronquial principal permeable. Se observa una imagen sugerente de una masa de forma irregular con densidad de partes blandas, adyacente y en contacto con el hilio pulmonar derecho, ubicada en la región central del lóbulo superior derecho, con un diámetro aproximado de 15 mm. Nódulo no calcificado en plano cisural mayor a izquierda de 5 mm. Nódulo de 6 mm, segmento basal anterior del lóbulo inferior izquierdo. Nódulo parcialmente calcificado, de 5 mm de diámetro en segmento lingular superior. Se observa secuelas fibroretractiles caracterizadas por disminución de importante volumen, dilatación de estructuras bronquiales y engrosamiento con densidad de partes blandas sub pleural comprometiendo ambos vértices pulmonares, probablemente de secuelas de proceso granulomatoso antiguo, este mismo contexto se observa cierta distorsión de los lúmenes bronquiales en ambos hilios pulmonares. Pequeñas áreas de enfisema bibasales, aisladas. No observo derrame pleural. La aorta torácica es de calibre normal, alcanzado un diámetro de aproximadamente 3,6 cm a nivel de la aorta ascendente. Hay severas calcificaciones del plano valvular aórtica compatibles con antecedentes de estenosis aórtica. Calcificaciones de las arterias coronarias. Calcificaciones moderadas a nivel del arco aórtico, predominando en su cara inferior, también hay calcificación de los troncos supra aórticas. No observo adenopatías mediastínicas. Corazón de tamaño global conservado. No observo calcificaciones peri cardiacas. Se observa bronquiectasias cilíndricas en segmento medial del lóbulo medio.

Impresión diagnóstica:
La imagen descrita en la región peri hiliar derecha, impresiona corresponder a un nódulo pulmonar espiculado, se sugiere estudiar dirigidamente con estudio contrastado. Múltiples nódulos pulmonares no calcificados, de aspecto indeterminado. Secuelas fibro - retráctiles vía apical. Calcificación severa de la válvula aórtica, compatible con su antecedente de estenosis aórtica.